TC de tórax

Descripción de hallazgos:
Árbol tráqueo bronquial principal permeable. Pulmones adecuadamente insuflados. No se observa foco de condensación ni nódulos pulmonares sospechosos. Superficies pleurales y pericárdicas sin alteraciones. Corazón de tamaño normal. Grandes vasos mediastínicos de calibre y trayecto normales. Placas de ateroma en el arco aórtico. No se observa linfonodos mediastínicos mayores de 10 mm de diámetro menor. Esqueleto torácico sin lesiones traumáticas ni destructivas evidentes.

Impresión:
Examen sin evidencias de diseminación de la enfermedad de base en el tórax. Ateromatosis aórtica.